TC DE TÓRAX

DESCRIPCIÓN DE HALLAZGOS:
Árbol tráqueo-bronquial principal permeable. Pulmones bien insuflados, sin focos de condensación. Nódulo de 3mm en el segmento posterior del lóbulo superior derecho. Nódulo de 3mm en el segmento superior del lóbulo inferior izquierdo. No se observa derrame pleural. No se observa linfonodos mediastínicos aumentados de tamaño. Corazón de tamaño normal. Grandes vasos mediastínicos de trayecto y calibre normal. Pequeñas calcificaciones parietales en cayado aórtico. Dilatación esofágica difusa, con dudoso engrosamiento parietal a nivel de esófago distal. Pequeña hernia hiatal por deslizamiento.

IMPRESIÓN DIAGNÓSTICA:
Nódulos pulmonares de aspecto radiológico indeterminado bilaterales. Hernia hiatal por deslizamiento. Dudoso engrosamiento parietal de esófago distal, que se sugiere evaluar en forma dirigida si clínicamente se justifica.